INFORME DE TC DE TÓRAX
DESCRIPCIÓN DE HALLAZGOS: Aorta torácica de calibre y trayecto normal. Aorta ascendente mide 28 mm y aorta descendente mide 24 mm. No se observan imágenes sugerentes de disección o hematoma intramural. Corazón de tamaño normal. No se observan defectos de llene endovasculares en el árbol arterial pulmonar sugerentes con trombos. Tronco de la arteria pulmonar de 25 mm de diámetro. Relación VD/VI menor a uno. Ambos valores en rango normal. Superficies pleurales y pericardio sin alteraciones. Nódulo tiroideo en lóbulo izquierdo. Árbol tráqueo-bronquial principal permeable. No se observan imágenes de condensación ni nódulos. Patrón reticular bibasal en las zonas declives, que pueden estar en contexto de hipoinsuflación. Banda atelectásica de la língula. Esqueleto torácico sin lesiones.
IMPRESIÓN: Examen sin evidencias de síndrome aórtico agudo o tromboembolismo pulmonar. Nódulo tiroideo izquierdo.